Informe de TC de tórax
Hallazgos: Árbol traqueo bronquial principal permeable. No se observan focos de condensación. Nódulo sólido de 5 mm en el segmento posterior del LSD (imagen160), el que no era evidente en estudio previo, lo que puede guardar relación con factores técnicos (estudio previo con artefacto de movimiento). Pequeña imagen cistoidea de 8 mm en el segmento apicoposterior del LSI. Atelectasias subsegmentarias del LII y del lóbulo medio. Superficie pleural sin alteraciones. Corazón de tamaño aumentado a expensas cavidades izquierdas, hipertrofia y dilatación significativa del VI, con grosor del septum interventricular de aproximadamente 15 mm. Mínima cantidad de líquido pericárdico. Grandes vasos mediastínicos de calibre y trayecto conservados. No se observan linfonodos mediastínicos aumentados de tamaño. Esqueleto torácico sin lesiones infiltrativas evidentes.
Impresión diagnóstica: Nódulo pulmonar derecho de naturaleza indeterminada. Cardiomegalia.